Tomografía computada de tórax
Hallazgos: Masa pulmonar en lóbulo medio de 7.2 x 7.6 cm de diámetros mayores en el plano axial (en examen previo medía 4.6 cm). Presenta realce heterogéneo tras la administración de medio de contraste. Es de contornos lobulados y con amplia zona de contacto con mediastino. Produce colapso del bronquio para el lóbulo medio. Engrosamiento bronquial y de septos interlobulillares en el lóbulo superior derecho y ambos lóbulos inferiores. Adenopatías cervicales derechas de hasta 14 mm. Adenopatías mediastínicas en ubicación paratraqueal superior derecha de hasta 12 mm, paratraqueal inferior derecha de 27 mm, paratraqueal inferior izquierda de 11mm, en ventana aortopulmonar de 19 mm y subcarinal de 22 mm Adenopatías hiliares bilaterales de hasta 22 mm a derecha. Dilatación de la arteria pulmonar, mide 32 mm a nivel de la bifuracación. Derrame pleural moderado, a derecha con loculación en relación a la masa descrita. Derrama leve a izquierda. Corazón de tamaño normal con derrame pericárdico leve.
Impresión diagnóstica: Masa pulmonar compatible con diagnóstico de referencia. Signos de linfangitis carcinomatosa. Adenopatías cervicales, hiliares y mediastínicas. Derrame pleural bilateral, con un lóculo anterior en el lado derecho.. Dilatación de la arteria pulmonar. Derrame pericárdico leve.